TOMOGRAFÍA COMPUTADA DE TÓRAX

HALLAZGOS:
Árbol traqueo-bronquial principal permeable. No se identifican imágenes de condensación. Nódulos pulmonares sólidos de 3 y 4 mm en segmento superior del lóbulo inferior derecho y en el segmento basal posterior del lóbulo inferior izquierdo respectivamente (imágenes 119 y 233). Pequeña opacidad nodular de 2mm de morfología triangular en segmento anterior del lóbulo superior izquierdo (imagen 143), con el aspecto de un linfonodo intrapulmonar. Numerosos nódulos calcificados bilaterales e hasta 4mm, benignos. Banda atelectásica basal izquierda. Superficies pleurales y pericardio sin alteraciones. Corazón de tamaño normal. Grandes vasos mediastínicos de calibre y trayecto conservados. No se identifican linfonodos mediastínicos aumentados de tamaño. Esqueleto torácico sin lesiones traumáticas ni destructivas evidentes. Leve espondilosis dorsal. Hernia hiatal, sin signos de complicación.

IMPRESIÓN:
Dos pequeños nódulos pulmonares, indeterminados. Hernia hiatal.